TC de tórax

Descripción de hallazgos:
Árbol tráqueo-bronquial principal permeable. Grandes vasos mediastínicos de trayecto y calibre normal. Tronco de la arteria pulmonar mide 24mm. Pulmones sin imágenes de condensación. Opacidades pleuropulmonares apicales de aspecto residual. Atelectasia subsegmentaria basal izquierda, del segmento anteromedial y subsegmentaria lingular inferior. No se observan nódulos mayores de 3mm. Leve enfisema centrolobulillar y paraseptal bilateral, mayor hacia los ápices. No se observa derrame pleural ni neumotórax. No se observa linfonodos mediastínicos aumentados de tamaño. Ganglio hiliar derecho de 9 mm. Ganglio hiliar izquierdo de 8. 5 mm. Corazón de tamaño normal. No se observa derrame pericárdico. En ventana ósea no se identifican lesiones infiltrativas ni traumáticas.

Impresión diagnóstica:
Linfonodos hiliares aumentadas de tamaño, hallazgo inespecífico. Leve enfisema centrolobulillar y paraseptal.